Informe de TC de tórax
Hallazgos: Árbol traqueo bronquial principal permeable. No se observa imágenes de condensación ni nódulos mayores de 4 mm. Superficies pleurales y pericardio sin alteraciones. Corazón de tamaño normal. Ateromatosis calcificada de arterias coronarias. Grandes vasos mediastínicos de trayecto y calibre normales. Ateromatosis cálcica de aorta descendente y vasos supraaórticos. No se observan linfonodos mediastínicos aumentados de tamaño. Linfonodo calcificado hiliar derecho de 8 mm. Esqueleto torácico sin lesiones traumáticas ni destructivas.
Impresión diagnóstica: Examen sin signos de diseminación intratorácica. Ateromatosis aorto-coronaria y de vasos supraaórticos.